Hallazgos:
Artefacto de movimiento respiratorio. Adecuado contraste de arteria pulmonar, ramas lobares y segmentarias. No se observa defectos de llene sugerentes de trombos. Tronco de la arteria pulmonar de calibre normal, mide aproximadamente 24 mm. Corazón de tamaño conservado. Linfonodos mediastínicos de tamaño normal. Vía aérea principal permeable, con algunas secreciones en el lumen de tráquea y bronquios fuentes. Engrosamiento bronquial bilateral. Foco de condensación que compromete gran parte del lóbulo inferior izquierdo. Opacidades de relleno alveolar de predominio periférico en el lóbulo inferior derecho. Densidades nodulares peribronquiales y centrolobulillares con atenuación en vidrio esmerilado bilaterales. No se observa derrame pleural ni neumotórax. Fractura de clavícula derecha con signos de consolidación patológica. Aplastamiento de cuerpos vertebrales dorsales medios.

Impresión:
Examen sin evidencias de tromboembolismo pulmonar. Foco de condensación en el lóbulo inferior izquierdo y escasas opacidades de relleno alveolar derecho compatible con neumonía, asociado a signos de bronquiolitis infecciosa bilateral.